INFORME DE TC DE TÓRAX
ANTECEDENTES CLÍNICOS: Hemoptisis en estudio. Obs. Neo pulmonar versus otro primario. Enfisema centrolobulillar y paraseptal comprometiendo fundamentalmente los lóbulos superiores. En el lóbulo inferior derecho se identifica una masa de 8,2 cm de diámetro en el eje mayor, que contacta la superficie pleural posterior Pequeños nodulos menores de 5 mm de diámetro en el lobulo superior izquierdo y lobulo medio. Adenopatías hiliares derechas y mediastínicas subcarinales, las de mayor tamaño de aproximadamente 2,5 y 2,7 cm de diámetro. En el mediastino medio se observa linfonodos paratraqueales derechos de aproximadamente 10 mm en el eje menor. También se observa algunos linfonodos aorto-pulmonares y paratraqueales izquierdos de aproximadamente 7 mm. Placas ateromatosas calcificadas en las paredes aórticas. Camaras cardiacas de tamaño normal. Calcificaciones en arterias coronarias. Nódulo heterogéneo de 4 cm de diámetro en la glándula suprarrenal derecha. Lesión lítica expansiva del cuerpo de esternón.
IMPRESIÓN: Las imágenes compatibles con un neo pulmonar primario, con adenopatías hiliares y mediastínicas . Nódulo de la glándula suprarrenal y lesión lítica esternal compatible con metástasis. Enfisema pulmonar. Ateromatosis calcica aortica y coronaria.